Tomografía computada de tórax

Hallazgos:
Árbol tráqueo-bronquial principal permeable. Grandes vasos mediastínicos de trayecto y calibre normal. Placas calcificadas en las paredes aorticas. El tronco de la arteria pulmonar se observa de calibre normal. No se identifica imágenes de trombo. Atelectasia cicatricial en el lóbulo superior izquierdo. Escasas densidades reticulares intralobulillares corticales en ambos pulmones con bronquiolectasias por traccion, lo que indica desarrollo de fibrosis. No se observa nódulos pulmonares. No se observa derrame pleural. No se observa linfonodos mediastínicos aumentados de tamaño. Corazón de tamaño normal.

Impresión:
Examen negativo para tromboembolismo pulmonar. Secuelas de neumonitis actinica en el lóbulo superior izquierdo. Escasos signos de fibrosis cortical en ambos pulmones.